Tomografía computada de tórax

Hallazgos:
Cáncer gástrico, etapificación. Hallazgos. Vía aérea principal permeable. Mínima dilatación bronquial cilíndrica bilateral. No se observa focos de condensación. Nódulos calcificados pequeños asociados a bandas parenquimatosas retráctiles en el segmento apical del lóbulo superior derecho, de aspecto residual. Leve enfisema pulmonar paraseptal. Nódulo pulmonar sólido adyacente a la cisura mayor izquierda, de 4 mm, pudiera corresponder a un linfonodo intrapulmonar No se observa derrame pleural. Glándula tiroides aumentada de tamaño, con nódulos bilaterales. Grandes vasos mediastínicos permeables y de calibre conservado. Calcificaciones parietales en aorta descendente. Corazón de tamaño normal, no se observa o derrame pericárdico. Calcificaciones en arterias coronarias. No se observan adenopatías según criterio de tamaño. Acentuados cambios degenerativos glenohumerales, especialmente a derecha, con calcificaciones en las partes blandas adyacentes. No se identificaron lesiones óseas de carácter agresivo.

Impresión:
Sin evidencia de diseminación torácica. Bocio nodular. Ateromatosis aortocoronaria. Enfisema pulmonar.